TC de tórax
Hallazgos: Aorta y arteria pulmonar de calibre normales. Corazón y grandes vasos sin alteraciones significativas. La vía aérea central es de trayecto y calibre normales. En segmento medial del lóbulo medio se ve un nódulo poligonal alargado de 4 a 5 mm, no se observan otros nódulos pulmonares. No hay adenopatías mediastínicas hiliares ni supraclaviculares. Estructura ósea sin alteraciones.
Impresión: Pequeño nódulo pulmonar de aspecto indeterminado.